TC DE TÓRAX
ANTECEDENTES CLÍNICOS: Control tumor testicular.
HALLAZGOS: Vía aérea principal permeable. No se observa focos de condensación ni nódulos pulmonares sospechosos. Los pequeños nódulos descritos en examen previo no presentan variaciones, la mayoría corresponde a linfonodos intrapulmonares o a estructuras vasculares. Superficie pleural lisa, sin derrame. Grandes vasos mediastínicos permeables y de calibre normal. Corazón de tamaño normal. No se observa adenopatías. Esqueleto torácico sin lesiones destructivas.
IMPRESIÓN: Sin evidencias de diseminación torácica.